Tomografía computada de tórax
Descripción de hallazgos: Examen limitado en su interpretación por artefacto de movimiento. Pulmones hipoinsuflados. Tráquea y bronquios principales permeables. No se observan focos de condensación pulmonar. Tampoco nódulos pulmonares sospechosos. Atelectasias subsegmentarias bilaterales. Moderado derrame pleural bilateral, que impresiona haber aumentado con respecto a última tomografía. Aumento de tamaño cardíaco , con aumento de tamaño de ambas aurículas. Calcificaciones coronarias. Pericardio fino. Grandes vasos mediastínicos sin alteraciones. Ateromatosis calcificada de la aorta y vasos supraaórticos. Linfonodos paratraqueales derechos e izquierdos y prevasculares, de hasta 11 mm. Secuela de fractura del séptimo arco costal posterior izquierdo. Cambios degenerativos multisegmentarios de la columna dorsal. Extenso edema del tejido celular subcutáneo, mayor a lo observado último estudio. Incidentalmente en imágenes visibles del abdomen superior se observan signos de daño hepático crónico.
Impresión: Moderado derrame pleural bilateral, mayor a lo observado último estudio. Cardiomegalia. Adenopatías mediastínicas, que pueden en contexto de congestión venosa Ateromatosis calcificada de la aorta y vasos supraaórticos.